DESCRIPCIÓN DE HALLAZGOS: Tráquea y bronquios principales permeables. Sonda a nivel del esófago torácico con extremo distal dirigido hacia el abdomen. La aorta torácica es de calibre normal, presentando moderada calcificación de los velos valvulares y del arco; escasa calcificación coronaria. Corazón de tamaño normal, discretas calcificaciones del anillo valvular mitral. Moderado derrame pleural bilateral que determina atelectasia pasiva en los segmentos basales posteriores de ambos lóbulos inferiores, con algunos contornos convexos a izquierda que podrían estar dados por loculación. No observo neumotórax. El parénquima pulmonar impresiona de arquitectura normal, destacando la presencia de un nódulo sólido, bien delimitado de 9 mm en el segmento basal anterior del lóbulo inferior izquierdo adyacente a la cisura. Otro nódulo de similares características de 6 mm en el segmento apicoposterior del lóbulo superior izquierdo. No observo lesiones óseas sospechosas.
IMPRESIÓN: Dos nódulos pulmonares de aspecto indeterminado. Derrame pleural bilateral. Atelectasia pasiva bibasal. Ateromatosis calcificada de la aorta. Esclerosis de la válvula aórtica.